Hallazgos:
Árbol traqueo-bronquial principal permeable. No se observa imágenes de condensación ni nódulos sospechosos. Atelectasias de los segmentos basales posteriores y laterales, de predominio derecho, de mayor cuantía respecto al previo. Derrame pleural laminar izquierdo. Superficies pleurales y pericardio sin alteraciones. Corazón de tamaño normal. Grandes vasos mediastínicos de trayecto y calibre normales. No se observa linfonodos mediastínicos aumentados de tamaño. Nódulo tiroideo hipodenso de 7 mm a derecha. Espondilosis dorsal leve. No se observa lesiones infiltrativas evidentes. Secuelas de fracturas costales anteriores bilaterales. Catéter yugular derecho con extremo distal en aurícula derecha. Sonda de alimentación avanzada al abdomen. Pequeña hernia hiatal por deslizamiento.

Impresión:
Atelectasias bibasales, de predominio derecho, de mayor cuantía respecto al previo. Derrame pleural laminar izquierdo, sin cambios. Nódulo tiroideo derecho.